TC de tórax
Descripción de hallazgos: Árbol traqueo-bronquial principal permeable. Nódulo sólido con una pequeña cavitación excéntrica, de contornos espiculados, que compromete el segmento basal posterior del LID, mide 29 mm en su eje mayor, determina oclusión de bronquio subsegmentario basal posterior. Nódulo sólido subpleural de 5 mm en el segmento posterior del LSI. Superficies pleurales y pericardio sin alteraciones. Corazón de tamaño normal. Grandes vasos mediastínicos de trayecto y calibre normales. Ateromatosis cálcica de la aorta y coronaria derecha. Adenopatías hiliar derecha de 9 mm, subcarinal de 11 mm., y linfonodos para traqueal alto derecho de 8 mm. Esqueleto torácico sin lesiones traumáticas ni infiltrativas evidentes.
Impresión: Nódulo pulmonar del LID de aspecto sospechoso de una lesión neoplásica. Adenopatías hiliar derecha y subcarinal, linfonodo de tamaño límite en ubicación paratraqueal alta derecha. Nódulo sólido en el LSI, indeterminado.